INFORME DE TC DE TÓRAX

HALLAZGOS:
El nódulo del segmento basal lateral del lóbulo inferior derecho, presenta algunas imágenes aéreas en su interior, compatibles con cavitación y ha aumentado levemente de tamaño respecto a examen de Octubre del 2015, actualmente mide 18 mm y medía 16 mm en el mismo corte; este nódulo medía 8 mm en Noviembre de 2014. El nódulo del segmento basal lateral del lóbulo inferior izquierdo se observa también de mayor tamaño, mide actualmente 25 mm; medía 22 mm en Octubre del 2015 y 17 mm en Febrero del 2015 (medido en cortes axiales). No han aparecido nuevos nódulos ni imágenes de condensación. Cambios quirúrgicos y suturas en ambos hemitórax. Persisten opacidades lineales de aspecto residual en el segmento posterior del lóbulo superior derecho y basal lateral del inferior izquierdo. Banda atelectásica en el segmento lingular inferior del lóbulo superior izquierdo. No se observa derrame pleural. Grandes vasos mediastínicos de trayecto y calibre conservados. Corazón de tamaño normal. Pericardio sin alteraciones. Linfonodo subaórtico de 9 mm en su eje menor, de mayor tamaño que examen previo (medía 6 mm en su eje menor). No se observa otras adenopatías mediastínicas. Reservorio de quimioterapia subcutáneo supraclavicular derecho, con extremo distal insinuado en aurícula derecha. No se observan lesiones óseas traumáticas ni destructivas.

IMPRESIÓN:
Nódulos pulmonares en ambos lóbulos inferiores compatibles con implantes secundarios, de mayor tamaño que en estudios previos. Adenopatía subaórtica. Resto del estudio sin variaciones.